TC de tórax
Hallazgos: Se logra adecuado contraste a nivel de arteria pulmonar y ramas segmentarias. Se observa defectos de llene no oclusivos a nivel de la arteria lobar superior e interlobar derecha y de la arteria interlobar izquierda, que se extienden a nivel segmentario y subsegmentario, compatible con trombos. Se identifican condensaciones triangulares hipodensas, de base pleural, en los segmentos basal anterior y lateral derechos, compatibles con infarto pulmonar. Arteria pulmonar a nivel de la bifurcación de calibre normal, mide 23mm. Cámaras cardiacas de tamaño normal, sin desviación de septo y con relación VD/VI menor a 1. Árbol tráqueo-bronquial principal permeable. Grandes vasos mediastínicos de trayecto y calibre normal Opacidad en banda basal derecha, compatible con atelectasia subsegmentaria. No se observa derrame pleural. No se observan linfonodos mediastínicos, ni hiliares aumentados de tamaño.
Impresión: Signos de tromboembolismo pulmonar, sin signos de sobrecarga derecha. Pequeños infartos pulmonares en segmentos basal anterior y lateral derechos.